Hallazgos: Examen técnicamente adecuado, con buena opacificación de la aorta torácica y de la arteria pulmonar. No se observa defectos de llene en el árbol arterial pulmonar compatibles con trombos. Tronco de la arteria pulmonar de 23 mm de diámetro. La aorta ascendente mide 28 mm. No se identifica flap de disección ni imágenes sugerentes de hematomas intramurales a nivel de la aorta torácica. Cámaras cardiacas de tamaño conservado, con relación VD/VI < 1. Grandes vasos mediastínicos sin alteraciones. Linfonodos mediastínicos hiliares derechos prominentes, sin configurar adenopatías. Superficies pleurales y pericardio sin alteraciones. Árbol traqueo-bronquial principal permeable. Nódulos calcificados apicales derechos, el mayor de 6 mm (imagen 45), de aspecto residual. Nódulo de 2 mm. en el segmento superior del lóbulo inferior derecho, inespecífico. No se observan imágenes de condensación. Finas densidades lineales hacia las zonas declive de ambos campos pulmonares, que impresionan estar determinadas por fenómenos hipoventilatorios. Esqueleto torácico sin lesiones traumáticas ni infiltrativas evidentes.
Impresión: Nódulos pulmonares apicales derechos calcificados, de aspecto residual y pequeño nódulo basal derecho, inespecífico.